Tomografía computada de tórax

Hallazgos:
Examen limitado parcialmente por artefacto de movimiento. Árbol traqueo-bronquial principal permeable. Cánula de traqueostomía a 57 mm de la carina. Persiste discreto engrosamiento de las paredes bronquiales. Algunas secreciones árbol bronquial derecho. No se observa imágenes categóricas de condensación. Ascenso del hemidiafragma izquierdo con atelectasia parcial del lóbulo inferior izquierdo y derrame pleural laminar ipsilateral, sin cambios significativos. Derrame pleural laminar derecho. Bandas atelectásicas bibasales mayores a izquierda. El nódulo de 11 mm del segmento anterior del lóbulo superior derecho (imagen 141), no presenta variaciones significativas. No han aparecido nuevos nódulos pulmonares. Enfisema pulmonar centrolobulillar y paraseptal de predominio en lóbulos superiores. Grandes vasos mediastínicos de trayecto conservado. Dilatación aórtica de hasta 47 mm de la porción supradiafragmática, sin cambios significativos. Ateromatosis aórtica, con placas hipodensas parcialmente calcificadas. Corazón de tamaño normal. No se observa derrame pericárdico. Persiste de similar tamaño la adenopatía hiliar derecha de 25 mm. Sonda enteral con extremo distal en fondo gástrico. Catéter venoso subclavio izquierdo, con extremo distal en vena cava superior.

Impresión diagnóstica:
Persiste atelectasia parcial de lóbulo inferior izquierdo. Derrame pleural bilateral leve Adenopatía hiliar derecha, sin cambios. Nódulo pulmonar derecho de naturaleza indeterminada, estable. Resto del estudio no muestra nuevos hallazgos.